TC de tórax
Hallazgos: Árbol traqueo-bronquial principal permeable. No se observa focos de condensación ni nódulos sospechosos. Bandas atelectásicas subsegmentarias bibasales y en la língula. No se observa derrame pleural. Corazón de tamaño normal. Superficie pericárdica sin alteraciones. Grandes vasos mediastínicos de trayecto y calibre normales. No se observan adenopatías mediastínicas. Nódulo tiroideo izquierdo, hipodenso que mide 3 mm. No se observan lesiones óseas destructivas. Cambios degenerativos dorsales.
Impresión: Atelectasias subsegmentarias bilaterales. Nódulo tiroideo izquierdo subcentimétrico .